TOMOGRAFÍA COMPUTADA DE TÓRAX
HALLAZGOS: Árbol traqueo-bronquial principal permeable. Se mantiene de similar extensión el fino retículo intralobulillar periférico, que compromete la periferia de ambos lóbulos inferiores, y que se acompaña de bronquiolectasias por tracción aisladas. No se observan focos de condensación ni nódulos sospechosos. No se identifica derrame pleural. Corazón de tamaño normal. Pericardio sin alteraciones. Grandes vasos mediastínicos de trayecto y calibre normales. No se observan linfonodos mediastínicos aumentados de tamaño. Esqueleto torácico sin lesiones.
IMPRESIÓN DIAGNÓSTICA: Enfermedad pulmonar intersticial sin signos de progresión.